INFORME DE TC DE TÓRAX
DESCRIPCIÓN DE HALLAZGOS: Vía aérea principal permeable. Leve engrosamiento bronquial perihiliar bilateral. No se observa focos de condensación. Nódulos pulmonares bilaterales sin cambios respecto a estudio previo, el de mayor tamaño se ubica peribroncovascular en el segmento basal anteromedial del lóbulo inferior izquierdo (imagen de 176), mide 5 mm de diámetro. No han aparecido otros nódulos. Atelectasias subsegmentarias lingular y en el LM. Corazón de tamaño normal. Calcificaciones en el trayecto de las arterias coronarias. Grandes vasos mediastínicos de calibre y trayectos normales. Ateromas calcificados en el arco aórtico, arteria subclavia derecha y en arterias coronarias. No se observa adenopatías hiliares ni mediastínicas. Superficies pleurales y pericárdicas sin alteraciones. No se observa lesiones óseas traumáticas ni destructivas en el esqueleto óseo visualizado.
IMPRESIÓN DIAGNÓSTICA: Nódulos pulmonares bilaterales de naturaleza indeterminada, sin cambios respecto a estudio previo. Ateromatosis aortocoronaria.